HALLAZGOS:
Arteria pulmonar y sus ramas lobares y segmentarias permeables, de calibre y trayecto conservados, sin imágenes intraluminales sugerentes de trombos. Aorta de trayecto y calibre normales Cavidades cardíacas de características habituales. No observo linfonodos mediastinicos aumentados de tamaño. Tráquea y bronquios principales permeables. Parénquima pulmonar de adecuada transparencia. No se observan condensaciones ni nódulos No se observa derrame pleural ni neumotórax.

IMPRESIÓN:
Exámen sin signos actuales de TEP hasta ramas segmentarias.